Hallazgos: Tráquea y bronquios principales permeables. Moderado neumotórax derecho asociado a atelectasia subsegmentaria del pulmón derecho. No se evidencian bullas subpleurales. Reservorio subcutáneo en la pared torácica superior derecha con extremo distal del catéter en vena cava superior, leves cambios inflamatorios del subcutáneo en torno al reservorio. Corazón de tamaño normal, material espontáneamente hiperdenso en el lumen del tronco y ambas ramas de la arteria pulmonar, muy sugerente de tromboembolismo, a corroborar con estudio angiográfico. Aorta torácica de calibre normal con calcificación moderada del arco y segmento descendente. No hay derrame pleural.
Impresión: Hallazgos sugerentes de tromboembolismo pulmonar, a corroborar con angioTC. Moderado neumotórax derecho, sin imagen de bulla subpleural. Ateromatosis cálcica aórtica.